TC de tórax

Descripción de hallazgos:
Vía aérea principal permeable. No se observa imágenes de condensación. En control actual se ha hecho evidente la morfología poligonal del nódulo pericisural de 5 mm en el segmento lateral del lóbulo medio (imagen 166), el cual no ha variado de tamaño e impresiona corresponder a un linfonodo intrapulmonar. Existe otra opacidad nodular adosada a la cisura mayor en el lóbulo inferior derecho y también de morfología triangular, con el aspecto de un de linfonodo intrapulmonar (imagen 209). No han aparecido nuevos nódulos sospechosos. Superficies pleurales y pericardio sin alteraciones. Corazón de tamaño normal. Grandes vasos mediastínicos de calibre y trayecto normales. No se observa linfonodos mediastínicos aumentados de tamaño. Los pequeños nódulos mediastínicos paratraqueales de 2 mm y 6 mm, no han variado significativamente en tamaño. Esqueleto torácico sin lesiones destructivas ni infiltrativas evidentes.

Impresión:
Pequeño nódulos derechos, con el aspecto de linfonodos intrapulmonares, sin variaciones. Nódulos paratraqueales izquierdos sin cambios.